Informe de TC de tórax

Descripción de hallazgos:
Tubo traqueal bien posicionado. Tráquea y bronquios principales permeables, de calibre normal. Pulmones poco insuflados. Múltiples focos de condensación y opacidades en vidrio esmerilado asociado a engrosamiento septal de predominio periférico y en regiones posteriores que comprometen la totalidad de los lóbulos pulmonares. Los focos de condensación de mayor tamaño su ubican en los segmentos basales de ambos lóbulos inferiores. No se observa derrame pleural ni neumotórax. Mínima cantidad de líquido pericárdico en el receso que margina la aorta, no significativo. Aorta torácica ascendente aumentada de diámetro, alcanza los 42mm. Resto de segmentos la torácica de calibre normal. Tronco de la arteria pulmonar de calibre aumentado, mide 40 mm. Corazón aumentado de tamaño, con crecimiento de ambas aurículas. Calcificaciones en vasos coronarios. Adenopatías paratraqueales inferiores derechas de hasta 15 mm. Esqueleto torácico sin lesiones infiltrativas ni traumáticas evidentes. Cambios degenerativos de columna dorsal. Sonda enteral con extremo distal en antro gástrico. Catéter venoso central yugular derecho con extremo distal en la vena cava superior. Algunos cálculos calcificados intravesiculares.

Impresión diagnóstica:
Control de neumonía grave covid-19, con hallazgos compatibles con diagnóstico de referencia. Aumento de calibre del tronco pulmonar. Cardiomegalia, con crecimiento biauricular. Ateromatosis de vasos coronarios. Leve dilatación de la aorta ascendente. Adenopatías paratraqueales derechas. Colecistolitiasis.